Tomografía computada de tórax

Descripción de hallazgos:
Vía aérea principal permeable. No se observan imágenes de condensación. No se observa derrame pleural ni neumotórax. Grandes vasos mediastínicos de trayecto y calibre conservados. Corazón de tamaño normal. Linfonodos mediastínicos de tamaño normal. Nódulo hipodenso tiroideo derecho de 5 mm. Calcificaciones esplénicas de 3 mm, inespecíficas. Cambios degenerativos de columna dorsal.

Impresión diagnóstica:
Pequeño nódulo tiroideo derecho.